TC DE TÓRAX
HALLAZGOS: Árbol tráqueo-bronquial principal permeable. Grandes vasos mediastínicos de trayecto y calibre normal. Pulmones bien insuflados, sin sombras de condensación. Fenómenos atelectásicos segmentarios bibasales posteriores. En el segmento basal posterior del lóbulo inferior izquierdo se observa banda atelectásica con áreas de calcificación. En segmento superior del lóbulo inferior derecho y anterior basal del lóbulo inferior derecho se observan dos nódulos subpleurales de 5 y 3 mm respectivamente. No se observa derrame pleural. No se observa linfonodos mediastínicos aumentados de tamaño. Corazón de tamaño normal. Placas de ateroma calcificadas en el arco aórtico. Catéter venoso central con extremo distal en tronco venoso braquiocefálico derecho.
IMPRESIÓN: Nódulos pulmonares de aspecto indeterminado. Atelectasias bibasales segmentarias. Banda atelectásica de aspecto secuelar basal izquierda. Ateromatosis calcica de la aorta.